Informe de TC de tórax

Hallazgos:
Árbol traqueo-bronquial principal permeable. Pulmones sin imágenes de condensación Nódulos pulmonares en el segmento posterior del lóbulo superior derecho (imagen 98) y basal lateral del lóbulo inferior izquierdo (imagen 195) de 4 y 6 mm respectivamente, sin variaciones. Patrón de retículo subpleural bilateral, mayor en las bases pulmonares, asociado a algunas bronquiolectasias por tracción, especialmente en la base izquierda, estable. No se observa derrame pleural ni pericárdico. Corazón de tamaño normal Grandes vasos mediastínicos de trayecto y calibre normales. No se observa linfonodos mediastínicos aumentados de tamaño. Esqueleto torácico sin lesiones infiltrativas. Fracturas costales antiguas derechas. Discreta hipercaptación difusa de la superficie luminal de la pared esofágica, hallazgo inespecífico. Nódulo hipodenso tiroideo derecho.

Impresión:
Signos de enfermedad pulmonar intersticial, con elementos de fibrosis, con patrón de probable UIP, estable. Nódulos pulmonares de naturaleza indeterminada, en las ubicaciones descritas, sin cambios. Nódulo tiroideo derecho.